INFORME DE TC DE TÓRAX
HALLAZGOS: Árbol traqueo-bronquial principal permeable. Pulmones sin imágenes de condensación. Nódulo pulmonar sólido de 5 mm en el segmento basal anterior del LID (imagen 151). Se identifica algunos otros pequeños nódulos pulmonares de hasta 3 mm en el LM y língula (imágenes 136 y 151). Leve derrame pleural derecho y laminar izquierdo. Corazón de tamaño normal. Grandes vasos mediastínicos de trayecto y calibre normales. Múltiples adenopatías paratraqueales superiores e inferiores derechas, prevasculares, subcarinales, periesofágicas e hiliares derechas de hasta 18 mm. Adenopatías paracardíacas y en las cadenas mamarias internas de hasta 9 mm. En el tercio inferior del mediastino anterior y en situación paracardíaca derecha, se identifica una masa de partes blandas con realce, de contornos lobulados y bien definidos, homogénea, que mide 65 x 18 x 45, no presenta áreas quísticas ni calcificaciones en su espesor. Se encuentra en íntima relación al diafragma y pericardio, a los que impresiona no infiltrar. Esqueleto torácico sin lesiones destructivas ni infiltrativas evidentes.
IMPRESIÓN DIAGNÓSTICA: Masa de partes blandas del mediastino anterior y adenopatías mediastínicas e hiliares derechas, compatibles con diagnóstico de referencia. Pequeños nódulos pulmonares bilaterales de naturaleza indeterminada. Leve derrame pleural bilateral mayor a izquierda.